TOMOGRAFÍA COMPUTADA DE TÓRAX

HALLAZGOS:
Examen limitado por artefactos de movimiento respiratorio lo que dificulta la evaluación hacia las bases pulmonares. Buena opacificación de la arteria pulmonar y sus ramas principales, identificando defecto de llene central en rama para el segmento apicoposterior izquierdo, compatible con tromboembolismo pulmonar agudo. Tronco de la arteria pulmonar de 28 mm de diámetro. Cámaras cardiacas de tamaño conservado, con relación VD/VI < 1. Calcificación de arterias coronarias. Grandes vasos mediastínicos sin alteraciones. Placas calcificadas en aorta y vasos supraaorticos. . Extensa conglomerado adenopático subcarinal y retrotraqueal de 28 x 34 mm que se extiende hacia cefálico a la altura de T1, desplazando tráquea hacia anterior . Adenopatía prevascular izquierda de 26 x 20 mm. Adenopatías paratraqueales y paraaórticas de hasta 14 mm. Adenopatía paracardiaca derecha de 9 mm. No se observa derrame pericardico. Extenso derrame pleural derecho loculado, asociado engrosamiento nodular de la pleura, de aspecto secundario. Leve neumotórax derecho. Tubo de drenaje pleural con extremo distal en segmento posterior del lóbulo superior derecho. Atelectasia de segmentos basales de lóbulo inferior y en lóbulo superior derecho. Derrame pleural laminar izquierdo. Tráquea y bronquios principales permeables. No se observa imágenes de condensación. Masa de partes blandas de aproximadamente 16 x 4 x 14 cm, localizada por debajo de músculo pectoral mayor y deltoides derecho, alcanzando borde medial de la escápula ipsilateral, ejerce efecto de masa desplazando estructuras vasculares y compromete arcos costales superiores, con fractura del arco anterior de segunda costilla derecha. Edema de partes blandas de la pared torácica.

IMPRESIÓN:
Tromboembolismo pulmonar agudo en rama segmentaria del lóbulo superior izquierdo, sin signos de sobrecarga del VD. Extensa masa de aspecto neoplásico de pared torácica derecha. Considerar como posibilidad diagnostica sarcoma de partes blandas. Derrame pleural loculado derecho, asociado a engrosamiento nodular de la pleura, de aspecto secundario. Adenopatías mediastíncas. Leve neumotórax derecho. Tubo de drenaje en cavidad pleural.